TC de tórax
Hallazgos: Árbol tráqueo-bronquial principal permeable. No se observan focos de condensación, No se observan nódulos mayores de 4 mm. No se observa derrame pleural ni neumotórax. Grandes vasos mediastínicos de calibre conservado. Placas de ateromatosis mixtas aórticas, especialmente en trayecto de aorta descendente. Corazón de tamaño normal. Calcificaciones en arterias coronarias. Linfonodos mediastínicos de tamaño normal. El mayor de ellos de hasta 9 mm en eje menor en ventana aorto pulmonar, sin cambios con respecto a control previo.
Impresión: Examen sin evidencias de diseminación macroscópica intratorácica. Ateromatosis cálcica aórtica y de arterias coronarias.